Informe de TC de tórax
Hallazgos: Vía aérea principal permeable. No se observan focos de condensación. Tenues densidades centrolobulillares en la periferia de los lóbulos superiores. Opacidades reticulares periféricas en los lóbulos inferiores, mayores a derecha. Bandas parenquimatosas que corresponden a atelectasias subsegmentarias o imágenes cicatriciales en lóbulo medio y lóbulo inferior derecho. No se observa derrame pleural ni neumotórax. Superficies pleurales lisas. Grandes vasos mediastínicos de trayecto y calibre normales. Corazón de tamaño conservado. Calcificaciones en arterias coronarias. Linfonodos mediastínicos de tamaño normal. Placa y tornillos de osteosíntesis en el cuerpo del esternón. Fracturas costales derechas múltiples de aspecto antiguo.
Impresión: Sin signos sugerentes de silicosis. Tenue patrón reticular bilateral que puede corresponder a signos de enfermedad pulmonar difusa inicial. Ateromatosis cálcica de arterias coronarias.